Hallazgos:
Se logra adecuado contraste a nivel de arteria pulmonar y ramas segmentarias. Múltiples defectos de llene bilaterales, en rama pulmonar derecha, en arteria para el segmento apical y anterior del lóbulos superior derecho. En arteria para los segmentos medial del lóbulo medio, en arteria interlobar, comprometiendo a los segmentos superior y basales del lóbulo inferior derecho. A izquierda en arteria interlobar, en arteria para el segmento ápicoposterior, língula superior y basales del lóbulo inferior izquierdo. Arteria pulmonar a nivel de la bifurcación de calibre aumentado hasta 41 mm. Aumento de tamaño de cámaras cardiacas derechas, con desviación de septo y con relación VD/VI mayor a 1. Árbol tráqueo-bronquial principal permeable. Grandes vasos mediastínicos de trayecto y calibre normal. Pulmones bien insuflados. Condensación atelectasia basal izquierda. Tubo endotraqueal a 3,3 cm de la carina. Sonda nasogástrica con extremo distal en estómago. Derrame pleural bilateral. Lesiones líticas, algunas expansivas, en esternón, séptima costilla izquierda, segunda costilla derecha, sexta costilla derecha, fractura costal del quinto, décimo y duodécimo arco costal izquierdo, y sexta costilla derecha. Compromiso de columna vertebral en elementos posteriores de T10 y L1 con aplastamiento de esta última. Gran masa mamaria izquierda que mide aproximadamente 10 x 8 cm, asociado a la presencia de adenopatías axilares ipsilaterales y adenopatías cervicales derechas. No se observa linfonodos mediastínicos aumentados de tamaño.

Impresión diagnóstica:
Extenso tromboembolismo pulmonar con dilatación de arteria pulmonar y signos de sobrecarga ventricular derecha. Gran masa mamaria izquierda, con la presencia de adenopatías axilares y cervicales, y múltiples lesiones óseas de aspecto de implante secundario, con fracturas asociadas costales y de columna vertebral. Derrame pleural bilateral. Condensación atelectasia basal izquierda.